Descripción de hallazgos: Examen técnicamente adecuado, con buena opacificación de la arteria pulmonar y sus ramas. Se identifica un defecto de llene central en la arteria para el segmento posterior del lóbulo inferior izquierdo compatible con un trombo. Tronco de la arteria pulmonar de calibre normal, 21 mm de diámetro. Cámaras cardiacas de tamaño conservado, con relación VD/VI < 1. Restantes vasos mediastínicos sin alteraciones. No se observa linfonodos mediastínicos aumentados de tamaño. No se identifica derrame pleural ni pericárdico. Árbol traqueo-bronquial principal permeable. Pulmones adecuadamente insuflados, sin imágenes de condensación, nódulo calcificado en el segmento lateral del lóbulo medio, benigno. No se observa nódulos sospechosos. Esqueleto torácico sin lesiones.
Impresión: Hallazgos compatibles con tromboembolismo pulmonar agudo segmentario del lóbulo inferior izquierdo, sin signos de sobrecarga ventricular derecha.